Informe de TC de tórax

Descripción de hallazgos:
Tráquea y bronquios principales permeables, leve engrosamiento parietal bronquial difuso. Persisten sin cambios el nódulo subpleural del segmento basal lateral del LII de 4 mm (imagen 242) y nódulo de morfología triangular en la cisura menor de 5 mm (imagen 129) compatibles con linfonodos. No han aparecido otros nódulos. Sin condensación, derrame pleural ni neumotórax. No se observa linfonodos mediastínicos mayores de 10 mm. Corazón de tamaño normal. Sin derrame pericárdico. Grandes vasos mediastínicos de trayecto y calibre normal. Ateromatosis aórtica. Esqueleto torácico sin lesiones infiltrativas ni traumáticas. Cambios degenerativos en columna vertebral. Reservorio de quimioterapia en región pectoral derecha con extremo distal del catéter en vena cava superior. Pequeña hernia hiatal por deslizamiento. Bocio multinodular sin cambios. Hernia diafragmática posterior derecha con contenido adiposo.

Impresión:
Control sin evidencia de diseminación de primario conocido. Resto del estudio sin variaciones significativas.